TC de tórax
Descripción de hallazgos: Árbol traqueo-bronquial principal permeable. Similar distribución de compromiso pulmonar bilateral observando hacia las regiones superiores predominio del compromiso por vidrio esmerilado y engrosamiento liso de los septos en vez de las imágenes de condensación. Hacia el lóbulo medio y en lóbulos inferiores, si bien aún persisten los focos de condensación de mayor tamaño, se aprecia disminución de densidad de estos y leve mayor engrosamiento septal. No han aparecido nuevos focos de condensación. Ha aumentado el derrame pleural derecho, siendo leve y sin signos de organización categóricos. No identifico derrame pleural izquierdo. Corazón con calcificaciones en plano mitral. Pericardio sin derrame Adenopatías axilares sin cambios. Catéter venoso central subclavio izquierdo con extremo distal en vena cava superior. Se ha retirado la sonda enteral. Resto sin cambios.